DESCRIPCIÓN DE HALLAZGOS:
Árbol traqueo-bronquial principal permeable. Pulmones sin imágenes de condensación. Algunos pequeños nódulos bilaterales no mayores de 4 mm Superficies pleurales y pericardio sin alteraciones. Corazón de tamaño normal. Grandes vasos mediastínicos de calibre y trayecto normales. No se observa linfonodos mediastínicos mayores de 10 mm. Espondilosis dorsal multisegmentarias con nódulos de Schmörl. Leve acuñamiento de los cuerpos vertebrales desde T6 a T9. No se observa lesiones infiltrativas.

IMPRESIÓN DIAGNÓSTICA:
Pequeños nódulos pulmonares bilaterales de naturaleza indeterminada.